Informe de TC de tórax
Hallazgos: Árbol tráqueo-bronquial principal permeable. No se observa imágenes de condensación. Múltiples imágenes nodulares pulmonares sólidas de distribución al azar, de entre 3 y 19 mm, la mayor de ellas delimitable en el segmento medial del lóbulo medio adyacente a la vena cava superior, sin comprometerla (imagen 94, serie 1) Atelectasias bibasales asociadas a leve derrame pleural bilateral, mayor a izquierda. Superficie pericárdica sin alteraciones. Corazón de tamaño normal. Grandes vasos mediastínicos de calibre normal. Elongación de los troncos supraaórticos. Adenopatías paratraqueales superiores e inferiores derechas, subcarinales, retrocrurales bilaterales e hiliares derechas de hasta 16 mm, de centro hipodenso. Esqueleto torácico sin lesiones evidentes. Espondilosis dorsal baja. Reservorio de quimioterapia en las partes blandas de la región pectoral izquierda, con catéter en vena cava superior.
Impresión diagnóstica: Nódulos pulmonares bilaterales y adenopatías mediastínicas e hiliares derechas compatibles con implantes secundarios. Leve derrame pleural bilateral.